Informe de TC de tórax
Hallazgos: La colección pleural derecha ha disminuido de tamaño, la cavidad mayoritariamente ocupada por gas. Respecto a examen previo, la superficie pleural derecha muestra menor realce con el medio de contraste. Tubo de pleurostomía intercostal derecho con extremo distal en espacio pleural adyacente al lóbulo superior. Cicatrices parenquimatosas pulmonares con material de sutura bilaterales retractiles, de contornos nodulares a derecha, sin cambios. No observo opacidades pulmonares nuevas. Tráquea y bronquios principales permeables. Disminución del enfisema de partes blandas torácico derecho. Corazón y grandes vasos mediastínicos son de calibre y trayecto normal. Defecto de leve sugerente de trombosis ocupando parte del lumen de venas subclavia y yugular derechas. Disminución de tamaño de linfonodos hiliares derechos y subcarinales.
Impresión: Disminución de volumen y menor realce del empiema derecho, tubo de pleurostomía in situ. Posible trombosis yugulo subclavia derecha, se sugiere corroborar con Doppler.